Informe de TC de tórax

Hallazgos:
Examen con opacificación límite de la arteria pulmonar y sus ramas. En estas condiciones, no se observa imágenes que sugieran trombos en las ramas principales. El tronco de la arteria pulmonar mide 28 mm de diámetro. Cámaras cardiacas de tamaño aumentado, por dilatación del VD. Aorta de calibre normal. Adenopatías paratraqueales superiores e inferiores derechas de hasta 11 mm e hiliares de hasta 13 mm. Superficies pleurales y pericardio sin alteraciones. Árbol traqueo-bronquial principal permeable. El compromiso pulmonar bilateral mantiene la misma extensión que en examen previo, sin embargo, actualmente corresponde completamente a condensaciones, algunas con morfología lobulillar y en halo reverso, asociadas a discreta dilatación bronquial, de distribución predominantemente periférica medio - superior. Bandas subpleurales arciformes en la periferia del lóbulo medio y segmentos basal posterior y lateral del LID. Esqueleto torácico sin lesiones de aspecto agresivo.

Impresión:
Sin evidencias de tromboembolismo pulmonar. Neumonía multifocal, con características sugerentes de neumonía en organización. Dilatación ventricular derecha. Adenopatías mediastínicas e hiliares.